Informe de TC de tórax
Descripción de hallazgos: Vía aérea principal permeable. Tubo endotraqueal con extremo distal a 66 milímetros de la carina. Sonda enteral con extremo distal a nivel infradiafragmatico. Vía central subclavia izquierda, con extremo distal en vena cava superior. Persiste engrosamiento septal liso pulmonar bilateral, asociado a opacidades en vidrio esmerilado. Moderado derrame pleural bilateral, no tabicado que genera atelectasia parcial de los lóbulos inferiores. No se observa focos de condensación ni nódulos pulmonares sospechosos. Opacidad nodular en la periferia del lóbulo medio de aproximadamente 10 mm, no presente en examen previo. Grandes vasos mediastínicos permeables. Aumento de calibre del tronco arterial pulmonar hasta 45 mm, sin cambios. Corazón aumentado de tamaño, con crecimiento de las aurículas. Aumento de grosor de las paredes del VI. Calcificaciones en el plano valvular aórtico y extensas calcificaciones en arterias coronarias. No se observa derrame pericárdico. Nódulo mediastínico anterior izquierdo sin cambios, mide 18 mm. Aumento de volumen y densidad de las partes blandas cervicales inferiores y mediastínicas superiores, con algunas burbujas de gas, de aspecto postquirúrgico. Fino catéter de drenaje en la región cervical inferior anterior. No se observa colecciones cervicales delimitadas. Pequeños nódulos hipodensos tiroideos bilaterales. Resto sin cambios.
Impresión diagnóstica: Signos de edema pulmonar. Moderado derrame pleural bilateral, asociado a atelectasias de los lóbulos inferiores. Cardiomegalia e hipertrofia ventricular izquierda. Signos de hipertensión pulmonar. Ateromatosis aortocoronaria. Nódulo mediastínico anterior de naturaleza indeterminada, puede corresponder a adenopatía o ser de origen tímico, sin cambios. Cambios postquirúrgicos en región cervical inferior y mediastínica superior.